Tomografía computada de tórax
Hallazgos: Árbol traqueobronquial principal permeable. Grandes vasos mediastínicos sin alteraciones. Corazón de tamaño normal. Múltiples adenopatías mediastínicas e hiliares bilaterales, las mayores se ubican en región paratraqueal inferior derecha y subcarinal , miden hasta 70 y 50 mm respectivamenete en el plano coronal. Pulmones adecuadamente insuflados, sin imágenes de condensación . Nódulo calcificado de 3 mm en segmento basal posterior del LII. Moderado derrame pleural bilateral bibasal con atelectasias adyacentes probablemente de origen pasivo. Leve desplazamiento de grasa extrapleural con engrosamiento de tejidos blandos en ambos segmentos basales posteriores. Nodulo hiperdenso de 8 mm en cuerpo vertebral de 8º vértebra torácica. Cambios degenerativos de columna dorsal.
Impresión: Múltiples adenopatías mediastínicas e hiliares bilaterales conglomeradas compatible con síndrome linfoproliferativo crónico y que no producen estenosis de estructuras vasculares. Moderado derrame pleural bilateral asociado a atelectasias adyacentes y engrosamiento de tejidos blandos extrapleurales. Nodulo hiperdenso en octava vértebra torácica, posiblemente islote de osteocondensación.